TC de tórax

Hallazgos:
Catéter de quimioterapia yugular derecho con extremo distal en vena cava superior, se observa imagen hipodensa intraluminal central que compromete las venas yugular interna y braquiocefálica derechas,la vena yugular interna está dilatada, mientras que la braquiocefálica disminuida de calibre. Tráquea y bronquios principales permeables. Pequeños nódulos calcificados derechos, benignos. Bandas atelectásicas bibasales, língula y del lóbulo medio, subsegmentarias. No se observa condensaciones. Superficies pleurales y pericardio sin alteraciones. Corazón aumentado de tamaño, a expensas del ventrículo izquierdo. Saliente de perfil sacular subvalvular aórtica hacia el VD, de aproximadamente 15 x 15 mm contiene medio contraste en similar densidad que las cámaras izquierdas. Dilatación del tronco de la arteria pulmonar (38 mm) y de ramas intrapulmonares. Leve calcificación en el plano valvular aórtico. Aorta tortuosa. Dilatación aneurismática de aorta ascendente (41 mm), sin cambios. Ateromatosis parcialmente calcificada de las coronarias, aorta y vasos supraaórticos. No se identifican linfonodos mediastínicos mayores a 10 mm. No se observan lesiones óseas destructivas. Secuela de fractura del tercio medio del cuerpo del esternón y de arcos costales anteriores bilaterales.

Impresión:
Trombosis venosa profunda braquiocefálica y yugular derecha, de aspecto agudo sobre crónica. Examen sin evidencia de diseminación pulmonar. Signos de hipertensión pulmonar. Cardiomegalia, a expensas de cavidades izquierdas. Saliente de perfil sacular subvalvular aórtica, puede corresponder a un seudoaneurisma. Dilatación de aorta ascendente. Ateromatosis aortocoronaria.